Tomografía computada de tórax
Hallazgos: Árbol traqueo bronquial principal permeable. No se observan imágenes de condensación. Mínimo enfisema centrolobulillar y paraseptal. No se observa derrame pleural ni neumotórax. Grandes vasos mediastínicos de calibre normal. Algunas placas ateromatosas mixtas parietales aórticas. Corazón de tamaño normal. No se observa derrame pericárdico. Linfonodos mediastínicos de tamaño normal. Reservorio y catéter de quimioterapia subclavio izquierdo con extremo distal en vena cava superior. Pequeño nódulo de tejido adiposo de 24 mm entre los planos musculares de la región escapular derecha, posiblemente lipoma.
Impresión: Examen sin evidencias de diseminación intratorácica de enfermedad de base. Ateromatosis aórtica. Mínimo enfisema pulmonar.